TC de tórax
Descripción de hallazgos: Árbol traqueo-bronquial principal permeable. Pulmones sin imágenes de condensación. Engrosamientos pleuropulmonares apicales bilaterales. Dos nódulos sólidos menores de 3 mm en el segmento medial del LM (imágenes 189 y 206). Nódulo calcificado de 4 mm en el LSI, benigno. Dos imágenes pulmonares quísticas con contenido aéreo, de 13 mm en el LID. Atelectasias subsegmentarias bibasales. No hay imágenes de enfisema pulmonar. No se observa derrame pleural. Corazón de tamaño normal. Grandes vasos mediastínicos de trayecto y calibre normales. No se observan linfonodos mediastínicos aumentados de tamaño. Esqueleto torácico sin lesiones destructivas ni infiltrativas evidentes. Pequeña hernia hiatal por deslizamiento. Leve dilatación del esófago. Tiroides de tamaño normal, con algunas imágenes hipodensas de hasta 10 mm en el lóbulo izquierdo.
Impresión: Engrosamiento pleuropulmonar apical bilateral ¿fibroelastosis pleuropulmonar? Nódulos pulmonares derechos, indeterminados. Pequeños quistes pulmonares con contenido aéreo. Nódulos tiroideos que sugiere estudiar dirigidamente con ecografía. Pequeña hernia hiatal y leve dilatación esofágica.